Hallazgos: Tráquea y bronquios permeables, de calibre conservado. Parénquima pulmonar de estructura normal, sin focos de condensación ni nódulos sospechosos. No se observa derrame pleural. Grandes vasos del mediastino de trayecto y calibre conservado. Corazón de tamaño normal. Linfonodos mediastínicos levemente aumentados de tamaño, no mayores de 10 mm. No se observan adenopatías cervicales inferiores ni axilares.
Impresión diagnóstica: Linfonodos mediastínicos levemente aumentados de tamaño. No se observan otros hallazgos.